TC de tórax

Hallazgos:
Vía aérea principal permeable. No se observan imágenes de condensación. No han aparecido nódulos pulmonares sospechosos mayores de 5 mm. Nódulo peribronquial de 5 mm en el lóbulo superior derecho (imagen 184) sin variación con respecto a estudios previos y con características de linfonodo. No se aprecia derrame pleural ni pericárdico. Corazón de tamaño normal. Grandes vasos mediastínicos de calibre normal. No se identifican linfonodos mediastínicos aumentados de tamaño. No se identifican lesiones de aspecto agresivo en el esqueleto torácico. Cambios degenerativos multisegmentarios de la columna dorsal, con calcificación parcial del ligamento longitudinal anterior.

Impresión:
Sin evidencia de diseminación torácica.